INFORME DE TC DE TÓRAX

DESCRIPCIÓN DE HALLAZGOS:
Aorta torácica de calibre y trayecto conservados en todos sus segmentos. Medidas de la aorta: Segmento Medida (mm) Anillo valvular aórtico 25 Porción sinusal 31 Unión sino-tubular 24 Aorta ascendente 25 Arco aórtico transverso 20 Istmo 21 Aorta descendente 19 Aorta infradiafragmática 19 No se observan formaciones aneurismáticas, zonas estenóticas ni signos de disección. Tronco de la arteria pulmonar de 25 mm de diámetro, sin defectos luminales sugerentes de trombos en ramas principales ni lobares. Corazón de tamaño normal. No se observan adenopatías mediastínicas. Linfonodo hiliar derecho de 13 mm en su eje menor. No hay evidencia de derrame pleural o pericárdico. Árbol traqueo-bronquial principal permeable. Escaso contenido traqueal que cambia de localización en las distintas fases. Masa pulmonar heterogenea paramediastinica del segmento anterior del lóbulo superior derecho, que mide 60 x 30 mm en el eje axial, de contornos bien definidos, que presenta un componente hipodenso, posiblemente necrotico o liquido hacia lateral, pero su aspecto anteromedial capta contraste. Ocluye el lumen del bronquio para el segmento correspondiente. Bandas densas en el lóbulo inferior izquierdo en relación al segmento basal posterior, posiblemente en contexto de cambios postuquirúrgicos. No se identifican nódulos pulmonares mayores de 4 mm. Las imágenes del abdomen superior muestran un quiste cefalico y anterior al páncreas, que parece originarse del LI del higado, mide al menos 8 cm. Con calcificación parietal.

IMPRESIÓN DIAGNÓSTICA:
Masa del lóbulo superior derecho que ocluye el bronquio del segmento anterior del ese lóbulo, no es posible deteminar su naturaleza, se sugiere comparar con TC previas. Cambios postquirúrgicos del lóbulo inferior izquierdo. Adenopatía hiliar derecha. Voluminoso quiste hepático exofitico.